Hallazgos: Árbol tráqueo-bronquial principal permeable. Pulmones bien insuflados, sin focos de condensación. Patrón reticular intralobulillar bilateral asociado a bronquiolectasias por tracción, compatibles con fibrosis comprometiendo segmentos basales y posteriores. No se observa derrame pleural ni neumotórax. Linfonodos mediastínicos menores de 10 mm. Corazón de tamaño normal. Grandes vasos mediastínicos de trayecto y calibre normal. Dilatación de la vía biliar, con colédoco proximal de hasta 15 mm.
Impresión diagnóstica: Signos de enfermedad pulmonar intersticial difusa. Moderada dilatación de la vía biliar.